Hallazgos: Insuflación pulmonar adecuada. Banda parenquimatosa de aspecto residual en el segmento ápico posterior del lóbulo superior izquierdo. Bandas atelectásicas en língula y lóbulo medio. En ambos pulmones y particularmente notorio en las bases se observa un patrón de atenuación en mosaico, caracterizado por zonas parchadas de densidad en vidrio esmerilado Pequeña formación quística de 7 mm de diámetro en el segmento basal anterior del lóbulo inferior derecho , uno de 13 mm de diámetro en el segmento superior del lóbulo inferior izquierdo y dos de 5 mm de diámetro en el segmento lateral del lóbulo medio. Nódulo de 3 mm de diámetro en el segmento basal lateral del lóbulo inferior izquierdo. Nódulo de 8 mm de diámetro paracisural en el segmento superior del lóbulo inferior izquierdo. El árbol traqueobronquial principal se observa permeable. En el pulmón izquierdo se observa una variante anatómica con emergencia independiente del bronquio para el segmento ápico posterior del lóbulo superior. Cámaras cardíacas de tamaño normal. Estructuras vasculares mediastínicas sin alteraciones sólo algunas placas calcificadas en las paredes aórticas. No se observan linfonodos mediastínicos aumentados de tamaño.
Impresión: Las áreas de atenuación en vidrio esmerilado en mosaico y las formaciones quísticas pulmonares pueden guardar relación con una neumonitis por hipersensibilidad o neumonia linfoidea intersticial. Si existe antecedente de tabaquismo, considerar la posibilidad de neumonia descamativa. Pequeños nodulos pulmonares de naturaleza indeterminada.